HALLAZGOS:
Examen técnicamente adecuado, con buena opacificación de la arteria pulmonar y sus ramas. No se observan defectos de llene en el árbol arterial pulmonar compatibles con trombos. El tronco de la arteria pulmonar de 25 mm de diámetro. Aumento de calibre de ambas arterias pulmonares, a derecha mide 30 mm y a izquierda 23 mm. Cámaras cardiacas de tamaño conservado, con relación VD/VI < 1. Mínima ateromatosis cálcica aórtica y de troncos supraórticos. Resto de grandes vasos mediastínicos sin alteraciones. Linfoadenopatías paratraqueales bilaterales, paraórticas y en la ventana aorto-pulmonar. Pericardio sin alteraciones. Leve a moderado derrame pleural bilateral. Árbol traqueo-bronquial principal permeable. Pulmones disminuidos de volumen en forma bilateral. Engrosamiento intersticial con patrón reticular de predominio subpleural con gradiente apico-basal asociado a imágenes en panal de abejas bilaterales, además de bronquiectasias y bronquioloectasias por tracción. Esqueleto torácico sin lesiones traumáticas ni infiltrativas evidentes. Lesiones focales hepáticas de aspecto quístico en los segmentos IV y VII, de hasta 10 mm.

IMPRESIÓN:
Examen sin evidencias de tromboembolismo pulmonar. Enfermedad pulmonar difusa con elementos de fibrosis que presenta un patrón consistente en UIP, asociado a aumento de calibre de ambas arterias pulmonares compatible con hipertensión pulmonar. Leve a moderado derrane pleural bilareral. Lesiones focales hepáticas de aspecto quístico.